Tomografía computada de tórax
Hallazgos: Examen técnicamente adecuado, con buena opacificación de la arteria pulmonar y sus ramas. No se observan defectos de llene en el árbol arterial pulmonar compatibles con trombos. Tronco de la arteria pulmonar de 25 mm de diámetro. Cámaras cardiacas de tamaño conservado, con relación VD/VI < 1. Grandes vasos mediastínicos sin alteraciones. No se observan linfonodos mediastínicos aumentados de tamaño. Superficies pleurales y pericardio sin alteraciones. Árbol traqueo-bronquial principal permeable. Compromiso parenquimatoso pulmonar con áreas bilaterales parcheadas en vidrio esmerilado de predominio basal derechas, Enfisema centrilobulillar y paraseptal difuso. Bulas pulmonares apicales bilaterales Foco de condensación en el LID y pequeño foco en el segmento apico posterior del LSI. Esqueleto torácico sin lesiones traumáticas ni infiltrativas evidentes. Sonda enteral con extremo distal gástrico.
Impresión: Examen sin evidencias de tromboembolismo pulmonar. Foco de condensacion en el LID Enfisema centrilobulillar y paraseptal difuso Bulas apicales bilaterales Aumento de tamaño de cavidades cardiacas.